Informe de TC de tórax

Descripción de hallazgos:
Árbol tráqueo-bronquial principal permeable. Grandes vasos mediastínicos de trayecto y calibre normal. Placas calcificadas en las paredes aorticas. Avanzado enfisema pulmonar centroacinar y paraseptal, con grandes bulas en los segmentos superiores de ambos lóbulos inferiores. En el segmento basal anterior del lóbulo inferior derecho se observa una opacidad focal triangular de 2,4 cm en el eje craneo caudal , con base de implantación en la superficie diafragmática, donde mide 1,5 cm de diámetro en el plano axial. Su centro es hipodenso. No se observa derrame pleural. No se observa linfonodos mediastínicos aumentados de tamaño. Corazón de tamaño normal. Calcificaciones en territorio de arterias coronarias.

Impresión diagnóstica:
Avanzado enfisema pulmonar. Opacidad focal en el lóbulo inferior derecho de naturaleza indeterminada. Por su forma triangular, posiblemente corresponde a lesión cicatricial. Se sugiere control.